Hallazgos: Examen técnicamente adecuado, con buena opacificación de la arteria pulmonar y sus ramas. No se observan defectos de llene en el árbol arterial pulmonar compatibles con trombos. Tronco de la arteria pulmonar de 28 mm de diámetro. Cámaras cardiacas de tamaño conservado, con relación VD/VI < 1. Calcificación de arterias coronarias. Grandes vasos mediastínicos de trayecto y calibre normal. Ateromatosis aórtica parcialmente calcificada. No se observan linfonodos mediastínicos aumentados de tamaño. Superficies pleurales y pericardio sin alteraciones. Árbol traqueo-bronquial principal permeable. Aumento de la extensión de las opacidades en vidrio esmerilado particularmente en lóbulos superiores y regiones medias. Persisten las imágenes de condensación y de relleno alveolar de predominio periférico, aunque han disminuido hacia las bases. Enfisema centrolobulillar leve y paraseptal sustancial, de predominio en lóbulos superiores. Esqueleto torácico sin lesiones traumáticas ni infiltrativas evidentes. En porciones visibles del abdomen se identifica esteatosis hepática, colecistolitiasis y una lesión renal izquierda de 29 mm de aspecto quística.
Impresión: Examen sin evidencias de tromboembolismo pulmonar. Aumento del compromiso pulmonar multifocal determinado por aumento de las opacidades en vidrio esmerilado. Han disminuido en parte las imágenes de condensación hacia las bases pulmonares. Enfisema pulmonar bilateral. Ateromatosis aórtica y coronaria. Esteatosis hepática. Colecistolitiasis. Lesión de aspecto quística renal izquierda.